HALLAZGOS:
Examen técnicamente limitado por artefacto de movimiento. En estas condiciones: Árbol traqueo-bronquial principal permeable. No se observan imágenes de condensación. Bandas atelectásicas en los segmentos anteriores de ambos lóbulos superiores y en el segmento posterior del LII, asociado a focos de atenuación en vidrio esmerilado, especialmente en lóbulos superiores. No se observa derrame pleural ni pericárdico. Corazón de tamaño normal. Ateromatosis aorto coronaria. Grandes vasos mediastínicos de trayecto normal, con diámetro conservado. No se observan linfonodos mediastínicos aumentados de tamaño. Imagen compatible con vesícula biliar en porcelana.

IMPRESIÓN:
Bandas atelectásicas en los lugares antes descritos.Los focos de atenuación en vidrio esmerilado podrían corresponder a etiología inflamatoria-infecciosa. Ateromatosis aorto coronaria. Vesícula biliar en porcelana.